Informe de TC de tórax

Hallazgos:
Tráquea y bronquios principales permeables, distorsión de los lúmenes bronquiales especialmente en el nivel segmentario, con zonas de bronco-estenosis, también existe algún grado de disminución del calibre a nivel del hilio pulmonar izquierdo, falta de representación del origen del bronquio ápico-posterior del lóbulo superior izquierdo, con atelectasia cicatricial distal. Patrón micronodular de distribución pre linfática con algunos nódulos calcificados, y confluyendo en algunas zonas de fibrosis retráctil, alteración que se distribuye en lóbulos superiores y segmentos superiores de los lóbulos inferiores. Enfisema pulmonar de carácter leve de distribución preferente centrolobulillar. No observo áreas de panalización. No hay derrame pleural ni derrame pericárdico. Aorta torácica con extensa calcificación del arco y segmento descendente. Ganglios mediastínicos con calcificación parcial de ubicación paratraqueal inferior, y en ambos hilios. Calcificación coronaria, corazón de tamaño normal. En las imágenes del abdomen superior muestran quistes renales. Nódulo tiroideo del istmo.

Impresión:
Compromiso pulmonar difuso de patrón micronodular y áreas de fibrosis retráctil confluente, plantea como primera posibilidad una silicosis. Adenopatías mediastínicas con calcificación parcial, y evidencias de hileitis fibrosante especialmente a izquierda, en este mismo contexto. Enfisema pulmonar de carácter leve. Ateromatosis aortocoronaria. Nódulo tiroideo.